TOMOGRAFÍA COMPUTADA DE TÓRAX
HALLAZGOS: Insuflación pulmonar adecuada. Arbol tráqueo bronquial permeable. Escasas imágenes de enfisema. En la base derecha se observa una imagen redondeada yuxtadiafragmática de aproximadamente 1.6 cm. de diámetro con áreas de atenuación de densidad de tejido adiposo. Cámaras cardíacas de tamaño normal. Las estructuras vasculares mediastínicas no presentan alteraciones. No se observa derrame pleural.
IMPRESIÓN: La imagen nodular de la base derecha impresiona corresponder a una lesión de estirpe grasa ¿pequeña hernia diafragmática?, ¿lipoma?. En el aspecto posterior derecho se observa una hernia de Boschdalek.